Tomografía computada de tórax

Antecedentes clínicos de sarcoma de Ewing en control. Se dispone de tomografía computada previa del 23 de noviembre del 2017 para comparar. Hallazgos. Tráquea y bronquios de calibre normal, permeables. No se han agregado lesiones nodulares pulmonares ni áreas de condensación. No hay evidencias de derrame pleural. Corazón de tamaño normal. Arteria pulmonar de calibre normal. Aorta calibre y trayecto normales. Vena cava superior permeable. Catéter leve de quimioterapia con extremo distal en vena cava superior. No se identifican adenopatías en mediastino ni axilas. Pared del tórax sin lesiones. Importante alteración estructural moteada en cuerpo vertebral de T3, sin cambios. Material de osteosíntesis con fijación posterior transpedicular en T2 y T4. No se identifican masas de partes blandas en lecho quirúrgico.

Impresión:
Control sarcoma de Ewing. Alteración estructural ósea en cuerpo vertebral de T3 que no ha variado respecto del control previo. No hay variación respecto del estudio previo.